Informe de TC de tórax

Hallazgos:
Respecto estudio previo se observa disminución de las imágenes de relleno alveolar pulmonar bilateral con compromiso predominante del campo pulmonar derecho y del lóbulo inferior izquierdo. En control actual se observan áreas en vidrio esmerilado de similar distribución, con pequeños focos de relleno alveolar en segmento posterior de lóbulo superior derecho. No se han agregado nuevas áreas de condensación. Persiste nódulo parcialmente calcificado en lóbulo inferior izquierdo, sin cambios. En relación a la imagen aneurismática sacular del aspecto lateral derecho de la aorta torácica, se ha instalado una prótesis endovascular con exclusión y signos trombosis de la lesión previamente descrita. No se observan signos de extravasación del medio contraste ni aumentos de tamaño de la lesión. No se identifica derrame pleural. Pericardio sin alteraciones. Corazón de tamaño normal. No se han agregado adenopatías mediastínicas ni axilares. Resto del examen sin variación.

Impresión:
Control de hemorragia hemorragia alveolar. Disminución de las imágenes de relleno alveolar, respecto del control previo. Imagen aneurismática sacular en aorta descendente torácica tratada con prótesis endovascular, sin evidencias de complicación.